TC DE TÓRAX
HALLAZGOS: Árbol tráqueo-bronquial principal permeable. Grandes vasos mediastínicos de trayecto y calibre normal. Tronco de la arteria pulmonar mide 22 mm. Ateromatosis calcica de la aorta descendente y arterias coronarias. Corazón de tamaño normal. Se observa bronquiectasias quísticas del bronquio del segmento posterior del LSD, asociado a engrosamiento peribronquial, con bandas atelectásicas del segmento anterior del LSD. Opacidades en vidrio esmerilado en la región basal del segmento anterior sugerente de cambios inflamatorios. No se observa derrame pleural. No se observa linfonodos mediastínicos aumentados de tamaño. Bocio difuso. Pequeña hernia de Bochdalek, con contenido graso en hemidiafragma izquierdo.
IMPRESIÓN DIAGNÓSTICA: Bronquiectasias en el LSD con cambios de aspecto inflamatorio-infeccioso en el segmento anterior. Bocio difuso. Pequeña hernia de Bochdalek.